Tomografía computada de tórax
Descripción de hallazgos: Arbol traqueo bronquial principal permeables. Grandes vasos mediastinicos de trayecto y calibre conservado. Pulmones bien insuflados, sin imágenes de condensación. En el presente control, persiste nódulo sólido en el segmento posterior del lóbulo superior derecho, que impresiona de leve mayor tamaño que en examen previo, actualmente mide 5 mm. Persisten pequeños nódulos sólidos subpleurales bilaterales, el mayor de ellos, ubicado en el segmento basal y lateral del lóbulo inferior izquierdo, y que mide 4 mm de diámetro mayor. Pequeña banda atelectásica en el segmento basal anterior derecho, de aspecto cicatricial. No se observa derrame pleural. No se observa linfonodos mediastinicos aumentados de tamaño. Corazón de tamaño normal.
Impresión: Control de Ca vesicular. Múltiples nódulos pulmonares, sin cambios respecto a examen previo, salvo leve mayor tamaño (no significativo) de aquel situado en el LSD.